Tomografía computada de tórax
Hallazgos: Tráquea y bronquios principales permeables. No se observan nódulos pulmonares ni focos de condensación. Vasos mediastínicos de calibre conservado. Calcificaciones parietales aórticas. No se observan linfonodos mediastínicos, hiliares ni parietales aumentados de tamaño. Silueta cardiaca de tamaño normal. No se observa derrame pleural ni pericárdico. Signos de espondilosis dorsal.
Impresión: Examen sin hallazgos sugerentes de compromiso torácico de patología de base.